TC de tórax
Hallazgos: Examen técnicamente adecuado, con buena opacificación de la arteria pulmonar y sus ramas. Pequeño defecto de llene que impresiona excéntrico, en la rama arterial para el segmento basal posterior y medial del lóbulo inferior derecho, compatible con un trombo. Tronco de la arteria pulmonar de 21 mm de diámetro. Cámaras cardiacas de tamaño conservado, con relación VD/VI < 1. Calcificaciones en vasos coronarios. Grandes vasos mediastínicos de calibre y trayecto conservados. Pequeñas placas calcificadas en arco aórtico, aorta descendente y en origen de vasos supraaórticos. No se observan linfonodos mediastínicos aumentados de tamaño. Pericardio sin alteraciones. Árbol traqueo-bronquial principal permeable. Pequeñas opacidades nodulares y tenue vidrio esmerilado en regiones apicales, de aspecto inespecífico. Opacidades lineales subpleurales y de predominio en bases pulmonares, posiblemente atelectásicas. Lesión esclerótica en el aspecto lateral izquierdo del cuerpo vertebral de T12, con densidad de 1200 UH, que posiblemente corresponde a un foco de enostosis. Espondilosis dorsal multisegmentaria.
Impresión: Signos de tromboembolismo pulmonar de una rama segmentaria basal derecha, sin signos de sobrecarga ventricular derecha. Ateromatosis aortocoronaria y de vasos supraaórticos.